Informe de TC de tórax
Descripción de hallazgos: Árbol traqueo-bronquial principal permeable. No se observa focos de condensación. Opacidad nodular subpleural del segmento basal posterior del lóbulo inferior derecho ha disminuido de tamaño en comparación estudio previo, mide 22 mm y anteriormente medía 25 mm (imagen 212). No observo otros nódulos sospechosos. Persisten imágenes retractiles de ambos lóbulos superiores asociado a bronquiectasias cilíndricas y nódulos calcificados, sin cambio respecto estudio previo. Opacidades subpleurales de predominio en lóbulos inferiores, sin cambios. Moderado enfisema centrilobulillar y paraseptal bilateral de los lóbulos superiores, sin cambios Leve engrosamiento pleural, mayor a derecha, en forma de placas pleurales calcificadas, que muestran incurvación y confluencia de estructuras broncovasculares adyacentes, sin cambio respecto estudio previo. Grandes vasos mediastínicos de calibre y trayecto normales. Corazón de tamaño normal. No se observan linfonodos mediastínicas ni hiliares aumentadas tamaño. No se observan lesiones óseas traumáticas ni destructivas.
Impresión: Nódulo del lóbulo inferior derecho, con leve disminución de tamaño, asociado a placas pleurales, pudiera ser secundario a exposición a asbesto. Lesiones de aspecto secuelar en lóbulos superiores, sin cambios. Moderado enfisema pulmonar, sin variación.